INFORME DE TC DE TÓRAX
Antecedentes clínicos de sospecha de disección aórtica. Hallazgos. Aorta de calibre y trayecto normales, con placas de ateroma calcificadas en el cayado, que compromete de origen de arteria subclavia izquierda no obstructiva. No se identifican flap de disección ni hematoma murales. Las medidas de la aorta son las siguientes Anillo aórtico 18 x 25 mm. Seno de Valsalva 30 x 30 x 29 mm. Unión sino tubular 25 x 25 mm. Aorta ascendente 30 x 33 mm. Aorta ascendente distal 30 x 33 mm. Cayado aórtico 25 x 26 mm. El istmo 20 x 22 mm. Aorta descendente proximal 21 x 22 mm. Aorta descendente supradiafragmática 21 x 22 mm. Corazón de tamaño y configuración normales. No se observa derrame pericárdico ni pleural. Arteria pulmonar de calibre normal, de 23 mm. Tráquea y bronquios de calibre normal, permeables. No se identifican áreas de condensación. Granuloma calcificado en lóbulo medio de 4 mm. No se identifican adenopatías mediastínicas. No se identifican lesiones óseas destructivas. Leves cambios degenerativos de la columna dorsal. Cálculo de 8 mm calicial superior renal derecho
IMPRESIÓN DIAGNÓSTICA: Leve ateromatosis aórtica y de arteria subclavia izquierda. Nefrolitiasis derecha.